Tomografía computada de tórax
Hallazgos: Árbol traqueo-bronquial principal permeable. Compromiso pulmonar bilateral tanto periférico como peribroncovascular, caracterizado por vidrio esmerilado y condensación, el vidrio esmerilado predomina en las regiones anteriores y superiores y lados condensaciones hacia posterior y las bases. No se identifican nódulos sospechosos. Superficies pleurales y pericardio sin alteraciones. Corazón de tamaño normal. Grandes vasos mediastínicos de trayecto y calibre normales. Ateromatosis aortocoronaria. No se observan linfonodos mediastínicos mayores de de 10 mm. Esqueleto torácico sin lesiones de aspecto agresivo.
Impresión diagnóstica: Los hallazgos descritos son altamente sugerentes de neumonía COVID 19. Ateromatosis aortocoronaria.